TOMOGRAFÍA COMPUTADA DE TÓRAX

DESCRIPCIÓN DE HALLAZGOS:
Tráquea y grandes bronquios permeables. Parénquima pulmonar de volumen y arquitectura conservadas, atelectasias subsegmentarias basales bilaterales. Corazón y vasos del mediastino de calibre y trayecto normal, ateromatosis cálcica de la aorta torácica. No hay adenopatías mediastínicas. Superficies pleurales, pericardio sin alteraciones. No observo lesiones óseas destructivas en esqueleto torácico.

IMPRESIÓN:
Sin evidencia de diseminación torácica. Ateromatosis aórtica.